Informe de TC de tórax
Hallazgos: Árbol traqueo-bronquial principal permeable. Pulmones sin imágenes de condensación. Nódulo de 3 mm en segmento basal lateral del lóbulo inferior derecho (imagen 176). Superficies pleurales y pericardio sin alteraciones. Corazón de tamaño normal. Grandes vasos mediastínicos de trayecto y calibre normales. No se observa linfonodos mediastínicos aumentados de tamaño. Esqueleto torácico sin lesiones traumáticas ni destructivas. Reservorio de quimioterapia en hemitórax derecho con extremo distal en vena cava superior.
Impresión: Nódulo pulmonar derecho de naturaleza indeterminada.